Tomografía computada de tórax
Descripción de hallazgos: Árbol tráqueo-bronquial permeable. No se identifica focos de condensación. Nódulo pulmonar sólido calcificado en el lóbulo superior izquierdo. Cambios residuales apicales bilaterales. No se observa derrame pleural. Pericardio sin alteraciones. Corazón de tamaño normal. Grandes vasos mediastínicos de calibre y trayecto normales. Linfonodo paratraqueal izquierdo levemente aumentado de tamaño, mide 11 mm. Aumento de tamaño difuso del lóbulo tiroideo derecho, mide hasta 29 mm de diámetro anteroposterior. Prótesis mamaria izquierda, con algunos repliegues en su interior y calcificaciones en su aspecto anterior. Esqueleto torácico sin lesiones traumáticas ni infiltrativas evidentes.
Impresión: Estudio sin evidencias de diseminación intratorácica de primario conocido. Linfonodo paratraqueal izquierdo levemente aumentado de tamaño. Aumento de tamaño del lóbulo tiroideo derecho.